Descripción de hallazgos: Árbol traqueo-bronquial principal permeable. Nódulos calcificados en segmento lateral de LII, benignos. No se observa nódulos sospechosos. Superficies pleurales y pericardio sin alteraciones. Corazón de tamaño normal. Grandes vasos mediastínicos de trayecto y calibre normales. El tronco de la arteria pulmonar mide 20 mm, la raíz de la aorta mide 29 mm. Placas de ateroma parietales aórticas Linfonodos paresofágicos derechos de menor tamaño que en TC previa, miden hasta 5 mm (medían 9 mm) y linfonodos paracardiacos derechos sin cambios. Esqueleto torácico sin lesiones. Reservorio con catéter venoso subclavio derecho con su extremo distal en vena innominada.
Impresión: Linfonodos mediastínicos paracardiacos derechos y paraesofágicos, estos últimos de menor tamaño que en examen previo. Ateromatosis aórtica.